TOMOGRAFÍA COMPUTADA DE TÓRAX

HALLAZGOS:
Pulmones disminuidos de volumen. Ambos presentan compromiso extenso caracterizado por imágenes en panal, el cual presenta una distribución preferente en las bases, con distribución cortical en el pulmón derecho y más cortical y central en el pulmón izquierdo. El árbol traqueobronquial principal se observa permeable. Las estructuras vasculares mediastínicas no presentan alteraciones. Calcificaciones parietales en aorta y ramas supraaórticas. Cámaras cardíacas de tamaño normal. Lesiones liticas en varios cuerpos vertebrales y arcos costales

IMPRESIÓN:
Enfermedad pulmonar difusa en estadio final (fibrosis). Metástasis óseas.